TC de tórax
Hallazgos: Catéter de quimio terapia subclavio izquierdo con extremo distal en vena cava superior. Arbol tráqueo bronquial principal permeable. Grandes vasos mediastínicos de trayecto y calibre normal. Pulmones bien insuflados sin focos de condensación. Nódulos pulmonares de 4 y 3 mm. pericisurales del segmento anterior del lóbulo inferior derecho y en el segmento basal posterior del lóbulo inferior izquierdo respectivamente ,sin cambios desde el 2008. No se observa derrame pleural ni neumotórax. No se observan linfonodos mediastínicos aumentados de tamaño. Corazón de tamaño normal. No se observa derrame pericárdico.
Impresión: Nódulos pulmonares estables, con características de benignidad.